Hallazgos:
Se logra adecuado contraste a nivel de arteria pulmonar y ramas segmentarias. No se observan defectos de llene sugerentes de trombos. Arteria pulmonar a nivel de la bifurcación de calibre normal, de 30 mm. Cámaras cardiacas de tamaño normal, sin desviación de septo y con relación VD/VI menor a 1. Árbol tráqueo-bronquial principal permeable. Grandes vasos mediastínicos de trayecto y calibre normal. Aumento de calibre de las arterias bronquiales de hasta 4.5 mm de grosor. Numerosas bronquiectasias cilíndricas, quísticas y varicosas comprometiendo todos los lóbulos, de predominio central, mayor en los lóbulos superiores. Estas bronquiectasias presentan difusamente paredes engrosadas y se asocian a impactación mucosa de la vía aérea distal. Particularmente en el lóbulo inferior izquierdo, se observa un foco de condensación en el segmento superior y densidades en árbol en brote que pueden corresponder a impactación mucosa de la vía aérea pequeña o bronquiolitis infecciosa. Ambos pulmones presentan además un patrón de atenuación en mosaico, compatible con cambios obstructivos de la vía aérea distal. No se observa derrame pleural. Linfonodos hiliares y mediastínicos levemente aumentados de tamaño.

Impresión:
Examen negativo para tromboembolismo pulmonar. Dilatación de arterias bronquiales. Hallazgos concordantes con el antecedente de fibrosis quística. Foco de condensación en el LII con opacidades centrolobulillares basales que pueden corresponder a bronquiolitis infecciosa o impactación mucosa distal de la vía aérea.